TC de tórax

Hallazgos:
Árbol traqueobronquial principal permeable. Pulmones adecuadamente insuflados. No se observan zonas de condensación. El nódulo descrito en la cisura menor, no presenta cambios. No se identifican nuevos nódulos. Superficies pleurales y pericardio sin alteraciones. Corazón de tamaño normal. Grandes vasos mediastínicos de trayecto y calibre normales. No se observan linfonodos mediastínicos aumentados de tamaño. Columna dorsal con cambios degenerativos. Esqueleto torácico sin lesiones destructivas o infiltrativas evidentes. Nódulo tiroideo izquierdo hipodenso, sin cambios. Nódulo calcificado subcutáneo de la región pectoral derecha, de 9 mm, sin variaciones. Reservorio de quimioterapia pectoral derecho, con catéter cuyo extremo distal se encuentra en vena cava superior.

Impresión:
Examen sin evidencias de diseminación torácica.